Hallazgos: Aorta y arteria pulmonar de calibre normal. No se observa defecto de llene en ramas arteriales pulmonares sugerente de trombos. Disminución de calibre de la vena cava inferior, que se extiende desde el nivel de la anastomosis cava - cava hacia proximal hasta su desembocadura en la aurícula izquierda, con diámetro mínimo filiforme en su porción subdiafragmática proximal a la anastomosis, dado por compresión extrínseca circunferencial por imagen con densidad líquida. No se observan imágenes categóricas de trombo intraluminal. No hay representación tras la inyección de medio de contraste de las venas hepática media e izquierda. Corazón de tamaño normal. Leve cantidad de líquido pericárdico. Linfonodos mediastínicos e hiliares de tamaño normal. Vía aérea principal permeable. Moderado derrame pleural derecho y leve a izquierda asociados a atelectasia parcial de los lóbulos inferiores. No se observa neumotórax.
Impresión: Disminución de calibre de vena cava inferior según lo descrito secundaria a compresión extrínseca por contenido líquido. Moderado derrame pleural derecho y leve a izquierda, asociado atelectasia parcial de los lóbulos inferiores. Trombosis de venas hepáticas media e izquierda.